Hallazgos: Neumonía en resolución. Hallazgos. El foco de condensación del lóbulo superior izquierdo ha disminuido de densidad y extensión, persistiendo una banda atelectásica con dilatación y distorsión de los bronquios, de aspecto residual. No ha aparecido otros foco de condensación. No se observa derrame pleural. La vía aérea central se observa permeable. Cardiomegalia leve.. Pequeñas calcificaciones en el plano valvular aórtico. Ateromatosis aórtica leve.
Impresión: Remisión del foco de condensación del LSI, con persistencia de banda atelectásica de aspecto residual.